TC de tórax
Descripción de hallazgos: Arbol traqueo bronquial permeable. Leve irregularidad de la pared superior del bronquio fuente izquierdo que desaparece casi completamente post maniobras de tos, por lo que impresiona corresponder a acúmulo de secreciones. . Grandes vasos mediastínicos de trayecto y calibre normal. Pulmones bien insuflados, sin imágenes de condensación. Leve enfisema centrolobulillar y paraseptal en ambos lóbulos superiores. No se observa derrame pleural. No se observa linfonodos mediastínicos aumentados de tamaño. Corazón de tamaño normal.
Impresión: Leve enfisema centrolobulillar y paraseptal en lóbulos superiores.